Informe de TC de tórax
Descripción de hallazgos: Aorta de calibre conservado, al igual que sus ramas se observa permeable, sin signos de disección. Calibre del tronco de la arteria pulmonar alcanza 2,5 cm. La relación entre el diámetro del ventrículo derecho y el ventrículo izquierdo es menor a 1. Corazón de tamaño normal. No se observa derrame pericárdico. No se observa derrame pleural. A nivel del parénquima pulmonar no observo focos de condensación ni imágenes de neumotórax.
Impresión: Examen sin hallazgos de significado patológico.